Informe de TC de tórax
Descripción de hallazgos: Adecuado contraste de arteria pulmonar y ramas principales. Dilatación y defecto de llene lineal central en la bifurcación de las ramas para los segmentos basales del lóbulo inferior derecho, con extensión a ramas subsegmentarias, de menor tamaño que en AngioTC de extremidades del 15 de enero de 2016. Tronco arterial pulmonar de calibre normal, mide 26 mm. Cámaras cardíacas de tamaño normal, con una relación VD/VI menor de 1. No se observa trombos intracavitarios. Linfonodos mediastínicos de tamaño normal. Aorta torácica de calibre normal, permeable, con algunas placas de ateroma parcialmente calcificadas en el arco aórtico. Vía aérea principal permeable. Traqueocele posterolateral derecho. No se observa focos de condensación ni nódulos pulmonares sospechosos. No se observa derrame pleural. Esqueleto torácico sin lesiones destructivas.
Impresión diagnóstica: Tromboembolismo pulmonar segmentario derecho de aspecto reciente, sin signos de sobrecarga ventricular derecha. Ateromatosis aórtica.